Tomografía computada de tórax
Hallazgos: Árbol traqueo-bronquial principal permeable. No se observan imágenes de condensación ni nódulos de carácter sospechoso. Leve derrame pleural bilateral, mayor a izquierda, con contenido denso hacia el aspecto más declive, sin imágenes de loculación. No se observa derrame pericárdico ni neumotórax. Corazón de tamaño normal. Grandes vasos mediastínicos de calibre y trayecto normales. Múltiples linfonodos mediastínicos, de mayor tamaño paratraqueales a derecha de hasta 10 mm de eje corto. Fracturas incompletas del quinto, sexto y séptimo arcos costales a derecha en su aspecto anterior. No se identifican otras lesiones traumáticas ni destructivas.
Impresión: Leve hemotórax bilateral, mayor izquierda. Fracturas incompletas de arcos costales a derecha. Adenopatías mediastínicas de aspecto reactivo.